INFORME DE TC DE TÓRAX

HALLAZGOS:
Vía aérea principal permeable. No se observa focos de condensación ni nódulos pulmonares de carácter sospechoso. Superficie pleural lisa, sin derrame. Grandes vasos del mediastino permeables y de calibre conservado. Corazón de tamaño normal. No se observa derrame pericárdico. Calcificaciones en arterias coronarias. No se observa adenopatías mediastínicas, hiliares ni axilares. Algunos linfonodos cervicales inferiores izquierdos aumentados de tamaño hasta 15 mm. No se observa lesiones óseas traumáticas o destructivas.

IMPRESIÓN DIAGNÓSTICA:
Adenopatías cervicales inferiores izquierdas. Ateromatosis coronaria.